TC de tórax

Descripción de hallazgos:
Árbol tráqueo bronquial principal de calibre normal, permeable. No se observa imágenes de condensación. Pequeño nódulo calcificado de 3 mm en el segmento basal posterior del lóbulo inferior derecho (imagen 153), benigno. Pequeños nódulos de 2 mm en el segmento basal lateral del lóbulo inferior derecho (imagen 185) y de 4 mm en relación a la cisura mayor izquierda (imagen 127). No se identifica linfonodos mediastínicos mayores de 10 mm. Superficies pleurales y pericardio sin alteraciones. Corazón de tamaño normal. Calcificaciones marginales en el cayado aórtico. Grandes vasos mediastínicos de trayecto y calibre normales. Esqueleto torácico visible sin alteraciones traumáticas ni destructivas. Signos de espondilosis multisegmentaria a nivel de columna dorsal. Osteocondrosis.

Impresión:
Pequeños nódulos pulmonares, inespecíficos. Leve ateromatosis aórtica.